Tomografía computada de tórax

Hallazgos:
Árbol traqueo-bronquial principal permeable. Pulmones hipoinsuflados. Leve enfisema centrolobulillar bilateral. Atelectasia parcial de lóbulo superior izquierdo y parcial del lóbulo inferior izquierdo, de leve menor magnitud que en examen previo. Material de sutura en la periferia del pulmón izquierdo y clip metálico mediastínico inferior izquierdo. Persiste opacidad parcialmente calcificada en LII, paramediastínica anterior, sin cambios Ha aumentado el neumotórax loculado izquierdo, actualmente moderado. La cantidad de líquido hiperdenso organizado en la región anterior del espacio pleural izquierdo, es de similar cuantía. Mínimo derrame pleural derecho. Ya no se observa el tubo de pleurostomía del espacio pleural izquierdo. Corazón aumentado de tamaño. Extensas calcificaciones en arterias coronarias y signos de cirugía de revascularización miocárdica. Vasos supraaórticos de trayecto y calibre normal. Algunas placas de ateroma en tronco braquiocefálico derecho y aorta. No se observa linfonodos mediastínicos mayores de 10 mm de diámetro menor. La fractura de arco posterior de 7ma costilla izquierda, de aspecto reciente, se ha desplazado con mayor distracción de sus segmentos. Secuelas de fracturas posteriores izquierdas sin cambios. Enfisema de partes blandas en la región axilar izquierda. Lesiones hipodensas en lóbulo hepático derecho y renal izquierda, sin cambios. Gastrostomía, bien posicionada.

Impresión:
Control de neumo-hemotórax con leve mayor cuantía del neumotórax. Atelectasia parcial de Lóbulo superior e inferior izquierdos. Mínimo derrame pleural derecho. Corazón aumentado de tamaño. Ateromatosis aortica y coronaria calcificada. Fracturas costales izquierdas según lo descrito. Enfisema de partes blandas en la región axilar izquierda.